TC de tórax
Hallazgos: Insuflación pulmonar adecuada. No se observan focos de condensación. Algunas densidades lineales de aspecto residual en ambos lóbulos inferiores y lóbulo medio. En el lóbulo inferior izquierdo se observan cinco pequeños nódulos menores de 3 a 4 mm de diámetro. El árbol traqueo bronquial principal se observa permeable. Las estructuras vasculares mediastínicas no presentan alteraciones. No se observan linfonodos mediastínicos aumentados de tamaño. Cámaras cardíacas de tamaño normal. No se observa derrame pericárdico. No se observa derrame pleural.